INFORME DE TC DE TÓRAX
DESCRIPCIÓN DE HALLAZGOS: Traquea y bronquios principales permeables. Parénquima pulmonar expandido, no observo masas ni nódulos mayores de 4 mm. Nódulo calcificado basal posterior derecho. Mediastino sin adenopatías. Corazón y grandes vasos de calibre y trayecto normal. No hay derrame pleural ni pericárdico. Válvula aórtica con calcificaciones en los velos de carácter moderado. Incidentalmente se ve dos nodulos de app 10 mm en mama izquierda.
IMPRESIÓN: Sin evidencia de diseminación torácica. Signos de valvulopatía aórtica.